TOMOGRAFÍA COMPUTADA DE TÓRAX

DESCRIPCIÓN DE HALLAZGOS:
Árbol tráqueo-bronquial principal permeable. Secreciones en tráquea y bronquios principales. Engrosamiento bronquial bilateral. No se observan imágenes de condensación ni nódulos sospechosos. Engrosamiento septal interlobulillar de predominio en ambos lóbulos superiores. Atelectasias subsegmentarias en lóbulo medio y língula. Superficies pleurales y pericardio sin alteraciones. No se observa derrame pleural. Corazón de tamaño normal. No se observa derrame pericárdico. Grandes vasos mediastínicos de trayecto y calibre normal. Ateromatosis aórtica. No se observa linfonodos mediastínicos aumentados de tamaño. Cálculo de 4 mm en grupo calicial superior del riñón izquierdo, no obstructivo. Fracturas antiguas de los arcos posteriores de la séptima , octava, novena y décima costillas izquierdas.

IMPRESIÓN:
Engrosamiento bronquial y septal interlobulillar bilateral, de probable origen inflamatorio - Infeccioso. Hallazgos imagenológicos no sugerentes de neumonía COVID -19, patrón atípico. Ateromatosis aórtica. Fracturas antiguas costales izquierdas. Litiasis renal izquierda, no obstructiva.